Descripción de hallazgos: Vía área principal permeable. No se observa imágenes de condensación. Algunos nódulos pulmonares bilaterales menores de 4 mm. Nódulo calcificado de 4 mm en el segmento anterior del lóbulo inferior derecho, benigno. No se observa derrame pleural ni neumotórax. Aorta y tronco de la arteria pulmonar permeables y de calibre normal. Cámaras cardíacas de tamaño normal. No se observa linfonodos mediastínicos ni hiliares mayores de 10 mm. Leve dilatación de las arterias bronquiales.
Impresión: Pequeños nódulos pulmonares bilaterales de naturaleza indeterminada.